Hallazgos:
Árbol tráqueo-bronquial principal permeable. El pequeño nódulo en lóbulo medio no presenta cambios. No se observan nódulos sospechosos. Superficies pleurales y pericardio sin alteraciones. Corazón de tamaño normal. Grandes vasos mediastínicos de trayecto y calibre normales. No se observa linfonodos mayores a 10 mm Esqueleto torácico sin evidencias de lesiones destructivas. Reservorio subcutáneo pectoral derecho con extremo distal a nivel de vena cava superior. Pequeñas imágenes hipodensas tiroideas de hasta 4 mm, sin cambios.

Impresión diagnóstica:
Examen sin evidencias de diseminación intratorácica de primario conocido.